Tomografía computada de tórax

Descripción de hallazgos:
Tráquea y bronquios permeables. Bronquiectasias cilíndricas en los lóbulos inferiores. Se observa compromiso parenquimatoso intersticial, dado por patrón reticular de distribución subpleural, más evidente en bases, asociado a panal su pleural, bronquioloectasias y bronquiectasias por tracción, también de predominio basal. La distribución de los hallazgos es heterogéneo con áreas normales que alternan con zonas de franca fibrosis. No se observan focos de condensación, micronódulos los signos sugerentes de atrapamiento aéreo. El patrón es levemente asimétrico con mayor compromiso en el lado izquierdo. Superficies pleurales y pericardio sin alteraciones. Corazón de tamaño normal. Dilatación del tronco de la arteria pulmonar, el cual mide 30 mm. Aorta con calcificaciones parietales. Resto de vasos mediastínicos sin alteraciones. No se observan adenopatías hiliares o mediastínicas. Esqueleto torácico sin lesiones de tipo lítico ni infiltrativo.

Impresión diagnóstica:
Enfermedad pulmonar intersticial con patrón de neumonía intersticial usual (UIP).